TC de tórax
Descripción de hallazgos: Árbol traqueo-bronquial principal permeable, con algunas secreciones mucosas en relación al bronquio fuente derecho. Pulmones adecuadamente insuflados, sin imágenes de condensación ni nódulos sospechosos. Superficies pleurales y pericardio sin alteraciones. Corazón aumentado de tamaño a expensas de VI. Extensas calcificaciones valvulares aórticas, con un score de calcio de 3025 unidades de Agatston. Grandes vasos mediastínicos de trayecto y calibre normales. La aorta ascendente mide 36 mm. Algunas placas ateromatosas calcificadas en el arco aórtico, aorta descendente y arterias carótidas comunes No se observan linfonodos mediastínicos aumentados de tamaño. Esqueleto torácico sin lesiones traumáticas recientes ni destructivas. Elementos de artrodesis en relación a los elementos posteriores de las vértebras dorsales bajas y aplastamiento del cuerpo vertebral de L1.
Impresión: Signos de valvulopatía aórtica. Ateromatosis aórtica y de vasos supraaórticos. Esteatosis hepática.